Tomografía computada de tórax
Hallazgos: Vía aérea principal permeable. Pulmones poco insuflados, con bandas atelectásicas en porción declive de los lóbulos inferiores. sin imágenes de condensación ni nódulos sospechosos. Imagen poligonal de 4 mm en lóbulo medio con aspecto de linfonodo (imagen 176). No se identifica derrame pleural significativo ni neumotórax. Corazón de tamaño a. No sumentadoe identifica derrame pericárdico. Grandes vasos mediastínicos de trayecto y calibre normales. Ateromatosis aórtica y de vasos supraaórticos. Tronco de la arteria pulmonar de 28 mm. Leve dilatación de las arterias bronquiales. No se observan linfonodos mediastínicos aumentados de tamaño. Pequeño nódulo nódulo tiroideo de 5 mm a izquierda. No se identifica lesiones óseas destructivas en el esqueleto torácico. Espondilosis dorsolumbar con formación de puentes óseos osteofitarios anteriores. Vía venosa yugular izquierdo con extremo distal en vena innominada.
Impresión diagnóstica: Aumento de tamaño de cavidades cardiacas Leve dilatación del tronco arteria pulmonar y arterias bronquiales. Pequeño nódulo tiroideo a izquierda.